TC de tórax
Hallazgos: Vía aérea principal permeable. Tubo traqueal en posición baja, a nivel de la carina. Han disminuido de tamaño los focos de condensación descritos en tomografía previa, actualmente corresponden a vidrio esmerilado parcheado. La línea Leve engrosamiento septal liso pulmonar bilateral, de aspecto congestivo. Atelectasia casi completa de los lóbulos inferiores. Derrame pleural leve bilateral, de similar cuantía. Grandes vasos mediastínicos permeables. En este control el tronco arterial pulmonar está dilatado, mide 32 mm. También hay dilatación de las ramas segmentarias. Corazón sin cambios. No se observa derrame pericárdico. Catéteres centrales periféricos bilaterales y yugular derecho con extremos en aurícula derecha. Las adenopatías axilares, cervicales inferiores y retropectorales izquierdas permanecen sin cambios. Adenopatías paracardíacas derechas de 9 mm, algo mayores que en examen previo. Resto del estudio no presenta cambios.